Informe de TC de tórax
Antecedente clínico: Como y. Hallazgos : Los focos pulmonares de condensación y en vidrio esmerilado previos han remitido parcialmente, con retracción y aumento de densidad de algunos de ellos , asociado a discreta dilatación bronquial y distorisión del parénquima pumonar. En el pulmón derecho han aparecido extensas áreas de atenuación en vidrio esmerilado en lóbulo superior e inferior derecho, con alguna bandas subpleurales con discreta dilatación bronquial. Vía aérea central permeable. Linfonodos mediastínicos sin cambios. Dilatación de la aorta ascendente. Corazón de tamaño normal. Pericardio fino. Derrame pleural laminar a izquierda.
Impresión: Control neumonía COVID19, con remisión parcial de focos preexistentes y aparición de extensos focos de vidrio esmerilado en pulmón derecho.